Tomografía computada de tórax
Hallazgos: Tráquea y bronquios fuentes principales permeables. Grandes vasos mediastínicos de trayecto conservado. Existe prominencia del tronco pulmonar y de ambas ramas principales pulmonares. Extenso compromiso del lobulo superior derecho, con areas de condensación y vidrio esmerilado. No se observa imagen de cavitacion. No se observa masa. Corazón de tamaño conservado. No se observa linfonodos aumentados de tamaño. Calcificaciones parietales a nivel del arco aórtico y aorta descendente. No se observan lesiones en ventana ósea . Derrame pleural derecho laminar. Pericardio normal.
Impresión: Condensación de lóbulo superior derecho sugerente de neumonia.